Tomografía computada de tórax
Hallazgos: Árbol traqueo-bronquial principal permeable. Nódulos pulmonares sólidos de 13 mm en el segmento apicoposterior del lóbulo superior izquierdo, (imagen 29), de 3 mm en segmento apical del lóbulo superior derecho (Imagen 37) y subpleural de 7 mm en el segmento lateral del lóbulo medio (imagen 165), sin cambios significativos de tamaño respecto a estudio previo. Nódulo cisural de 12 mm de morfología triangular en la cisura menor, compatible con linfonodo Leve enfisema paraseptal. Áreas parcheadas de vidrio esmerilado y mínimo retículo en porciones declives de ambos hemitórax, sin cambios significativos respecto a examen previo. No se observa derrame pleural ni pericárdico. Corazón de tamaño normal Grandes vasos mediastínicos de calibre conservados. Ateromatosis aortocoronaria y de vasos supraaórticos. Aorta descendente de trayecto tortuoso Esqueleto torácico sin lesiones traumáticas ni destructivas.
Impresión: Nódulos pulmonares conocidos, estables. Enfisema paraseptal leve. Ateromatosis aortocoronaria y de vasos supraaórticos.